Informe de TC de tórax

Hallazgos:
Examen técnicamente adecuado, con buena opacificación de la arteria pulmonar y sus ramas. No se observan defectos de llene en el árbol arterial pulmonar compatibles con trombos. Tronco de la arteria pulmonar de 26 mm de diámetro, normal. Cámaras cardiacas de tamaño conservado, con relación VD/VI < 1. Abombamiento del septum interauricular hacia la auricula derecha de 7 mm. Grandes vasos mediastínicos sin alteraciones. Reflujo leve del medio de contraste hacia la VCI. No se observa adenopatías mediastínicas ni hiliares. Superficies pleurales y pericardio sin alteraciones. Árbol traqueo-bronquial principal permeable. Pulmones adecuadamente insuflados, sin imágenes de condensación ni nódulos sospechosos. Esqueleto torácico sin lesiones traumáticas ni infiltrativas evidentes. Pequeña hernia diafragmática posterior derecha.

Impresión diagnóstica:
Examen sin evidencias de tromboembolismo pulmonar.